TC de tórax

Hallazgos:
Tráquea y bronquios principales permeables. Pequeño traqueocele posterolateral derecho. Tapones mucosos segmentarios y subsegmentarios. No se observan imágenes de condensación ni nódulos sospechosos. Enfisema centrolobulillar confluente. Quistes pulmonares izquierdos aislados de 6 mm. Superficies pleurales sin alteraciones. Corazón de tamaño normal. Calcificaciones coronarias. Pericardio fino. Grandes vasos mediastínicos peremables y calibre normal. Placas de ateromas calcificadas parietales aórticas y supraaórticas. Tres adenopatías epipericárdicas derechas de hasta 13 mm, una periesofágica de 11 mm y cuatro en la cadena mamaria derecha de hasta 12 mm. Contenido líquido esofágico. Nódulo tiroideo derecho de 31 mm. Pequeñas calcificaciones mamarias bilaterales. Nódulo subcutáneo de la región prepectoral derecha, mide 3 mm. Foco de aumento de densidad en cuarto arco costal lateral derecho, de bordes parcialmente delimitados que no destruye cortical.

Impresión:
Adenopatías epipericárdicas, periesofágica y en cadena mamaria derecha de aspecto secundario. Moderado enfisema pulmonar. Ateromatosis aortocoronaria y supraaórtica. Nódulo tiroideo derecho. Lesión esclerótica del cuarto arco costal y nódulo subcutáneo pectoral derechos, indeterminados.